Hallazgos: Examen limitado por artefacto de movimiento que degrada la calidad de la imagen. Estenosis de la vía aérea desde la región supraglótica hasta la tráquea distal, secundaria a engrosamiento parietal circunferencial, que aparentemente respeta la porción membranosa de la tráquea. Hacia distal, se observa colapso bronquial. Pulmones hipoinsuflados. Atelectasias subsegmentarias en lóbulos inferiores. Nódulo calcificado de 8 mm en el segmento superior del LII, junto con otros nódulos calcificados de menor tamaño en este mismo lóbulo. Superficies pleurales y pericardio sin alteraciones. Corazón de tamaño normal. Grandes vasos mediastínicos sin alteraciones. Linfonodos mediastínicos de tamaño conservado. Pequeña hernia hiatal por deslizamiento. Como hallazgo incidental se observa una lesión focal hepática hipovascular de 30 mm, en el segmento VIII, con calcificaciones adyacentes.
Impresión: Engrosamiento parietal circunferencial de laringe y tráquea, con severa disminución de calibre subglótico. En los diagnósticos diferenciales considerar policondritis recidivante. Nódulos pulmonares calcificados en el LII, de aspecto benigno. Atelectasias subsegmentarias en lóbulos inferiores. Pequeña hernia hiatal por deslizamiento.